Tomografía computada de tórax

Antecedentes clínicos:
Cáncer de recto, metastasectomía, control de quimioterapia. Se compara con examen del 2 de enero de 2018.

Hallazgos:
Vía aérea principal permeable. Cambios postquirúrgicos en el pulmón derecho. Leve enfisema pulmonar paraseptal. Nódulo sólido del segmento anterior del lóbulo superior izquierdo de 7 mm (previo 5 mm, imagen 114). Otro nódulo sólido en el segmento apical del lóbulo superior derecho de, 8 mm (previo 5 mm, imagen 95). El nódulo adyacente a cicatriz quirúrgica basal derecho mide 13 mm y medía 10 mm (imagen 257). No se observa derrame pleural. Grandes vasos del mediastino permeables y de calibre conservado. Calcificaciones parietales aórticas. Corazón de tamaño conservado, con un foco de adelgazamiento de la pared VI en el septo de aspecto secuelar isquémico. Calcificaciones coronarias y stent en arteria DA. Signos de cirugía de revascularización miocárdica. No se observa adenopatías mediastínicas. Reservorio de quimioterapia región pectoral anterior derecha, con extremo distal de catéter en vena cava superior. Secuela de fractura del quinto arco costal derecho. Alambres de esternotomía continuos. Electrodos epicárdicos.

Impresión:
Leve aumento de tamaño de los nódulos pulmonares bilaterales. Resto del estudio sin variaciones significativas.